Informe de TC de tórax

Hallazgos:
Árbol traqueo bronquial principal permeable. No se observan focos de condensación o vidrio esmerilado. Nódulo pulmonar de 6 mm en segmento apicoposterior del LSI (imagen 99), otro de forma ovalada de 5mm en segmento superior del lóbulo inferior derecho (imagen 181). Nódulos calcificados en el lóbulo superior izquierdo, benignos. Bandas atelectásicas bibasales. Derrame pleural laminar bilateral. Pericardio sin alteraciones. Corazón de tamaño normal. Dilatación del tronco pulmonar de hasta 37 mm, resto grandes vasos mediastínicos de trayecto y calibre normales. Calcificaciones extensas en aorta ascendente, arco aórtico, aorta descendente, troncos arteriales principales y arterias coronarias. Catéter venoso central en vena yugular derecha con extremo distal en vena cava superior. Marcapasos ubicado en región subcutánea pectoral izquierda, electrodos ingresan por vena subclavia izquierda y sus extremos distales se encuentran en aurícula derecha y ventrículo derecho. No se observan linfonodos mediastínicos aumentados de tamaño. Espondilosis multisegmentaria de la columna dorsal. Signos de fracturas del quinto, sexto y séptimo arco costal anterior izquierdo, con signos de consolidación en evolución. Glándula tiroides heterogénea, con pequeños nódulos hipodensos. Leve neumoperitoneo, posiblemente en contexto postquirúrgico.

Impresión diagnóstica:
Nódulos pulmonares bilaterales, de aspecto inespecífico. Dilatación en la arteria pulmonar, sugerente de hipertensión pulmonar. Derrame pleural laminar bilateral. Ateromatosis aortocoronaria. Nódulos tiroideos.